TC de tórax

Hallazgos:
Árbol traqueo-bronquial principal permeable. No se observa foco de condensación ni nódulos sospechosos. Tampoco signos de enfermedad pulmonar intersticial. No se observa derrame pleural ni pericárdico. Pericardio fino. Corazón de tamaño normal. Grandes vasos mediastínicos de calibre conservado. No se observan linfonodos mediastínicos mayores de 10 mm. Esqueleto torácico sin lesiones agresivas.

Impresión:
Examen sin hallazgos patológicos.